Hallazgos:
Tráquea y bronquios principales permeables. No se identifican focos de condensación ni nódulos sospechosos. Enfisema centrolobulillar leve en lóbulos superiores. Superficies pleurales sin alteraciones. Corazón de tamaño normal. Calcificación en la válvula aórtica. Pericardio sin alteraciones. Ateromatosis coronaria. Grandes vasos mediastínicos de trayecto y calibre normal. Ateromatosis de la aorta torácica y vasos supraaórticos. Ganglio periesofágico levemente aumentado de tamaño, aislado. Esqueleto torácico sin lesiones óseas de aspecto agresivo. Nódulos tiroideos hipodensos, el mayor de ellos de hasta 23 mm a izquierda.

Impresión:
Enfisema pulmonar leve. Ateromatosis aortocoronaria. Nódulos tiroideos.